Tomografía computada de tórax

Hallazgos:
Tráquea y bronquios principales permeables. No se identifica focos de condensación en ambos campos pulmonares. Pequeñas áreas hipodensas de distribución difusa en ambos campos, sin predominio apico-basal evidente, algunas presentan finas estructuras vasculares centrales, la mayoría no tiene pared perceptible Nódulo cavitado de 4 mm. en segmento posterior del LSD. No se observa derrame pleural. Corazón de tamaño normal. No se identifica derrame pericárdico. Grandes vasos mediastínicos de calibre normal. No se observa linfonodos mediastínicos mayores de 10 mm. de diámetro.

Impresión diagnóstica:
La alteracion descrita en parénquima pulmonar parece corresponder a una manifestación atípica de enfisema centrolobulillar, no se puede descartar una enfermedad quistica pulmonar, eventualmente realizar control con tomografía computada.